INFORME DE TC DE TÓRAX

DESCRIPCIÓN DE HALLAZGOS:
Importante elevación del hemidiafragma izquierdo, que determina condensación atelectásica pasiva del lóbulo inferior izquierdo. líquido laminar en el seno costofrénico posterior izquierdo, que se continúa con la colección líquida en la pared torácica posterior izquierda, de aproximadamente 3 cm, que contiene algunas burbujas de gas. En ambos campos pulmonares hay opacidades intersticiales, caracterizadas por interfases irregulares, opacidades lineales, y escasas bronquiectasias por tracción. No observo adenopatías mediastínicas. La aorta torácica presenta placas ateromatosas de superficie irregular en su porción ascendente y en el arco. No observo derrame pericárdico. No observo calcificaciones.

IMPRESIÓN:
Control post operatorio, cambios post quirúrgicos a nivel del hemidiafragma izquierdo, hay una pequeña colección líquida que se extiende a la pared torácica posterior izquierda. Fenómenos atelectásicos en la base pulmonar izquierda. Compromiso pulmonar intersticial, sin caracteres de especificidad si bien hay algunos elementos que sugieren algún grado de fibrosis. Ateromatosis de la aorta torácica.